INFORME DE TC DE TÓRAX

HALLAZGOS:
Árbol tráqueo-bronquial principal permeable. Grandes vasos mediastínicos de trayecto y calibre normal. Pulmones bien insuflados. Consolidacion del lobulo medio de 3 cm . Nodulos bilaterales de hasta 6 mm , algunos de ellos con cavitaciones. imagenes en arbol en bote bilaterales. Enfisema bilateral difuso centro acinar asociado a lesiones cistoideas de hasta 7mm. engrosamiento septal bilateral difuso. No se observa derrame pleural. Adenopatias mediastinicas de hasta 2 cm . Corazón de tamaño normal.

IMPRESIÓN:
Consolidacion del lobulo medio . Imagenes en arbol en bote bilaterales que sugieren compromiso de via aerea pequeña.. Nodulos bilaterales pequeños algunos de ellos con cavitaciones pueden ser inflamatrio infecciosos, controlar evolución . Enfisema bilateral difuso centro acinar asociado a lesiones cistoideas . Engrosamiento septal bilateral difuso. Adenopatias mediastinicas.